TC DE TÓRAX

ANTECEDENTES:
Sepsis foco no precisado, daño hepático crónico, epilepsia secundaria a HSA antigua, neumonía aspirativa y colitis isquémica recientes. Se compara con tomografía del 20 de septiembre.

DESCRIPCIÓN DE HALLAZGOS:
Artefacto por movimiento respiratorio, que degrada la calidad de imagen. Vía aérea principal permeable. Se ha retirado el tubo traqueal. Algunas secreciones en el bronquio fuente derecho e impactaciones mucosas en la vía aérea distal del lóbulo inferior izquierdo. No se observa focos de condensación. Atelectasia parcial del lóbulo inferior derecho, de menor tamaño que en examen previo. Extenso enfisema pulmonar. No se observa nódulos sospechosos. No se observa derrame pleural. Superficie pleural lisa. No hay representación de la vena yugular interna izquierda. Restantes vasos del mediastino permeables. Extensas placas de ateroma calcificadas parietales aórticas y en el origen de los troncos supraaórticos. Catéter central derecho con extremo distal en vena cava superior. Corazón de tamaño conservado, con algunas imágenes de aspecto secuelar isquémico en la región apical del VI. Extensas calcificaciones en arterias coronarias. No se observa derrame pericárdico. No se identifica adenopatías mediastínicas o hiliares. Sonda enteral avanzada a abdomen. Varios acuñamientos vertebrales dorsales medios e inferiores y lumbares. No se observa lesiones óseas infiltrativas.

IMPRESIÓN:
Atelectasia parcial del lóbulo inferior derecho. Extenso enfisema pulmonar. Ateromatosis aortocoronaria. Acuñamientos vertebrales dorsales y lumbares.